Informe de TC de tórax

Descripción de hallazgos:
Árbol tráqueo-bronquial principal permeable. No se identifican imágenes de condensación. Banda densa basal derecha, reflejando atelectasia subsegmentaria. Tenues opacidades hacia zonas de declive en ambos lóbulos inferiores, sugerente de hipoinsuflación. Nódulo sólido de 5 mm en segmento basal lateral del LII. (Imagen 110), presente en estudio previo, sin cambios. Grandes vasos mediastínicos de trayecto y calibre normal. El tronco de la arteria pulmonar mide 23 mm y la Aorta ascendente mide 30 mm. No se observa derrame pleural. No se observa linfonodos mediastínicos aumentados de tamaño. Corazón de tamaño normal.

Impresión:
Nódulo pulmonar basal izquierdo, inespecífico, sin cambios respecto a examen previo.